Tomografía computada de tórax

Descripción de hallazgos:
Traquea y bronquios principales permeables, de calibre conservado. Múltiples nódulos pulmonares bilaterales, que impresionan implantes secundarios. Grandes vasos mediastínicos de calibre conservado. Tronco de la arteria pulmonar mide 24 mm, relación VD/VI menor a 1. No se observan imágenes sugerentes de tromboembolismo pulmonar. Adenopatía periesofágica. Pleura y pericardio sin alteraciones. Corazón de tamaño normal. Estructura ósea conservada.

Impresión diagnóstica:
Nódulos pulmonares metastásicos bilaterales. No hay imagenes sugerentes de Tromboembiolismo pulmonar.